Tomografía computada de tórax
Hallazgos: Árbol traqueo-bronquial principal permeable. Abundante contenido de partes blandas en bronquio intermedio y lobar inferior izquierdo, y escasas traqueales. Traqueostomía bien posicionada, con extremo distal de la cánula a 53 mm de la carina. Pulmones poco insuflados. Foco de condensación en LID. Atelectasia parcial del LII. Trazas de enfisema centroacinar. No se observa nódulos sospechosos en parénquima evaluable. Leve derrame pleural derecho. Leve dilatación del VD. Pericardio fino. Calcificaciones coronarias. Leve dilatación de la aorta ascendente hasta 41 mm. Tronco de la arteria pulmonar mide 27 mm. Algunas placas cálcicas parietales en aorta descendente y origen arteria vertebral derecha. No se observan linfonodos mediastínicos aumentados de tamaño. Esqueleto torácico sin lesiones de aspecto agresivo.
Impresión: Neumonía del lóbulo inferior derecho asociada a leve derrame pleural ipsilateral. Por sus características considerar etiología aspirativa. Atelectasia parcial del lóbulo inferior izquierdo. Leve enfisema pulmonar. Ateromatosis aortocoronaria. Leve dilatación de la aorta ascendente y del ventrículo derecho.